Tomografía computada de tórax
Hallazgos: Árbol traqueo-bronquial principal permeable. No se observa condensación. Atelectasias subsegmentarias basal posterior bilateral. Imágenes fibrosas retractiles en segmento apical derecho Se identifican a lo menos 7 nódulos sólidos, el mayor mide 5 mm , forma lobulada se encuentra ubicado en segmento anterior LSD Superficies pleurales y pericardio sin alteraciones. No hay derrame pleural ni neumotorax Corazón de tamaño normal. Grandes vasos mediastínicos de trayecto y diámetro normales.Aorta ascendente mide 38 mm , aorta descendente 22 mm y el tronco de la arteria pulmonar 24 mm. Placas de ateroma calcificadas aorticas No se observan linfonodos mediastínicos aumentados de tamaño.Se identifican linfonodos calcificados hiliar izquierdo , traqueal inferiores y prevascular Esqueleto torácico sin lesiones. Imagen hipodensa de aspecto quistica, en lóbulo hepático izquierdo de 37x38 mm En los cortes visibles de páncreas se identifica dilatación de vía biliar extrahepatica de 11 mm , sin un factor obstructivo evidente y además una imagen de aspecto quistica en el cuerpo del páncreas 4 mm de diámetro
Impresión: Nódulos pulmonares bilaterales de naturaleza indeterminada Atelectasias subsegmentarias basales posteriores Ateromatosis calcica aortica Linfonodos mediastínicos calcificados y cambios retractiles fibrosos apical derecho, seculares Lesión focal hepática de aspecto quistico Dilatación de via biliar extrahepatica sin un factor obstructivo evidente Lesión de aspecto quistico unilicular en cuerpo de páncreas